Informe de TC de tórax

Descripción de hallazgos:
Tráquea y bronquios permeables, de calibre normal. Parénquima pulmonar de estructura conservada, sin focos de condensación. Bandas atelectásicas subsegmentarias en el lóbulo inferior derecho. Escasas opacidades en vidrio esmerilado en el lóbulo inferior izquierdo, posiblemente inflamatorias. No se observa derrame pleural. Grandes vasos mediastínicos de trayecto y calibre conservados. Placas de calcio en la pared aórtica en el cayado. Corazón de tamaño normal. Pericardio sin alteraciones. Linfonodos hiliares y mediastínicos de tamaño normal. Esteatosis hepática como hallazgo incidental.

Impresión:
Escasas opacidades en vidrio esmerilado en el lóbulo inferior izquierdo, posiblemente inflamatorias. Ateroesclerosis aórtica. Esteatosis hepática.